HALLAZGOS: Vía aérea principal permeable. No se observan imágenes de condensación. Algunos nódulos pulmonares bilaterales de hasta 5 mm, que no han variado de tamaño respecto a examen previo. No se observa derrame pleural ni neumotórax. Aorta permeable y de calibre conservado. Como variante, existe origen aberrante de arteria subclavia derecha. El tronco de la arteria pulmonar mide 32 mm. Corazón de tamaño normal. Mínima cantidad de líquido pericárdico. Linfonodos mediastínicos e hiliares de tamaño normal. Reservorio de quimioterapia en pared torácica anterior izquierda, con catéter con extremo en vena cava superior.
IMPRESIÓN: Nódulos pulmonares bilaterales de naturaleza indeterminada, estables en tamaño. Aumento de calibre del tronco de la arteria pulmonar.